TC de tórax
Hallazgos: Árbol traqueo-bronquial permeable. No se observa imágenes de condensación. Nódulos de 2 mm en el segmento superior del LII (imagen 144) y de 5 mm en el segmento apical del LSD (imagen 61). Nódulo paracisural ovalado en el segmento superior del LID (imagen 180), compatible con linfonodo intrapulmonar. No se observa derrame pleural ni pericárdico. Grandes vasos mediastínicos de trayecto y calibre normal. Aorta descendente y raíz aórtica con finas calcificaciones parietales. Corazón de tamaño normal. No se observa linfonodos mediastínicos aumentados de tamaño. Pequeños linfonodos axilares bilaterales, inespecíficos. No se observa lesiones óseas traumáticas ni destructivas en el esqueleto torácico. Nódulo con densidad de tejido adiposo de 19 mm del músculo subescapular izquierdo, posiblemente lipoma.
Impresión: Pequeños nódulos pulmonares, de naturaleza indeterminada. Ateromatosis aórtica.